Hallazgos:
Tronco de la arteria pulmonar de calibre normal, se obtuvo una adecuada opacificación con medio de contraste, con la cual se demuestra múltiples defectos de llene en las ramas lobares para los lóbulos superior e inferior a derecha e inferior izquierdo, ramas segmentarias medial y lateral del lóbulo medio, y ambas lingulares. La relación de diámetro entre ventrículo derecho y ventrículo izquierdo es menor a 1. En el parénquima pulmonar se observa múltiples opacidades en banda en ambos lóbulos inferiores, língula y lóbulo medio, que pueden corresponder a atelectasias subsegmentarias o imágenes cicatriciales. La aorta torácica presenta múltiples placas ateromatosas mixtas, es de calibre normal. Placa ateromatosa calcificada en la arteria descendente anterior. Corazón de tamaño normal. No hay derrame pericárdico. No observo derrame pleural.

Impresión diagnóstica:
Tromboembolismo pulmonar bilateral. Ateromatosis aorto-coronaria.